HALLAZGOS: Artefacto de movimiento respiratorio, que degrada la calidad de imagen. Adecuado contraste a nivel de arteria pulmonar y ramas segmentarias. No se observan defectos de llene sugerentes de trombos. Arteria pulmonar aumentada de calibre, mide 36 mm en el tronco; sus ramas se encuentran dilatadas y tortuosas. Cámaras cardiacas de tamaño conservado, sin desviación de septo y con relación VD/VI menor a 1. Derrame pericárdico de escasa cuantía. Aorta de calibre normal. Elongación de troncos supraaórticos. Árbol tráqueo-bronquial principal permeable. Extensas áreas de vidrio esmerilado pulmonares bilaterales, algunas de distribución en parche, especialmente a izquierda, asociadas a densidades reticulares y bronquiectasias y bronquiolectasias por tracción, sin claro gradiente apicobasal. No se observa panalización. Algunos focos de relleno alveolar en lóbulos superiores, mayor a derecha. No se observa derrame pleural. Linfonodos mediastínicos e hiliares aumentados de tamaño hasta 15 mm en región subcarinal.
IMPRESIÓN DIAGNÓSTICA: Examen sin evidencia de tromboembolismo pulmonar. Signos de enfermedad pulmonar difusa con elementos de fibrosis. La presencia de vidrio esmerilado y áreas de relleno alveolar sugieren infección sobreagregada o exacerbación. Signos de hipertensión pulmonar. Leve derrame pericárdico. Adenopatías hiliares y mediastínicas, que impresionan en contexto de enfermedad pulmonar difusa.